TOMOGRAFÍA COMPUTADA DE TÓRAX
HALLAZGOS: Neumomediastino de moderada cuantía. Árbol tráqueo-bronquial principal permeable. No se logra evidenciar lesión traqueo bronquial por éste método. Tubo endotraqueal bien posicionado. Grandes vasos mediastínicos de trayecto y calibre normal. Linfonodos mediastínicos de tamaño dentro de límites normales. Pulmones adecuadamente insuflados. Focos de condensación pulmonar en ambos lóbulos inferiores asociado a tenues opacidades en vidrio esmerilado. No se observa derrame pleural ni neumotórax. Corazón de tamaño normal. Moderado enfisema subcutáneo que se extiende desde los segmentos más cefálicos visibles hasta Enfisema subcutáneo bilateral en la región cervical y torácica alta.
IMPRESIÓN: Focos de condensación bibasales. Neumomediastino de moderada cuantía. Enfisema subcutáneo bilateral según lo descrito.